INFORME DE TC DE TÓRAX

HALLAZGOS:
Árbol tráqueo-bronquial principal permeable. Calcificaciones traqueales y bronquios principales. Grandes vasos mediastínicos de trayecto y calibre normal. Pulmones bien insuflados, sin imágenes de condensación Se identifican tres nódulos calcificados de 2 mm de diámetro, ubicados en segmento apicoposterior izquierdo, segmento anterior del lóbulo superior izquierdo y segmento medial del lóbulo medio derecho. Nódulo subpleural de 7 mm basal posterior izquierdo. No se observa derrame pleural. No se observa linfonodos mediastínicos aumentados de tamaño. Cardiomegalia. Escoliosis dextroconvexa y cambios degenerativos de columna dorsal.

IMPRESIÓN:
Nódulos pulmonares calcificados de características benignas. Nódulo subpleural basal izquierdo de naturaleza indeterminada. Escoliosis dorsal.